Informe de TC de tórax
Hallazgos: Múltiples placas ateromatosas, algunas calcificadas, a nivel del arco, aorta descendente y porciones de proximales de los troncos supraórticos. Se observa adecuado paso del medio de contraste a nivel del tronco braquicefálico, sus respectivas ramas subclavia y carótica derecha, así como también a nivel de arteria subclavia y carótida izquierda. En el tercio proximal de la subclavia derecha , inmediatamente distal a la emergencia de la carótida común y proximal a la arteria vertebral y mamaria interna observa estenosis focal corta , asociada a una angulación brusca del vaso, de aproximadamente un 50%. Grandes vasos de configuración y calibre conservado. Tráquea y bronquios principales permeables. Compromiso en vidrio esmerilado bilateral, de distribución difusa, identificándose tenues nódulos centro lobulillares que predominan en los lóbulos superiores. No se visualizan nódulos pulmonares. Superficies pleurales normales. Corazón de tamaño normal. Ateromatosis difusa de arterias coronarias. Linfonodos mediastínicos a nivel paratraqueal derecho y subcarinal, que miden hasta 14 mm de diámetro mayor.
Impresión: Ateromatosis aórtica de vasos supraaórticos y de arterias coronarias. Estenosis focal del tercio proximal de la arteria subclavia derecha. Signos de bronquiolitis respiratoria, probablemente en relación a uso de tabaco.